Tomografía computada de tórax
Descripción de hallazgos: Tubo traqueal bien posicionado, bronquios principales permeables. Ha aumentado extensa consolidación de ambos lóbulos inferiores, y han aparecido pequeñas cavitaciones especialmente en el lóbulo inferior derecho, los focos de bronquiolitis en lóbulos superiores han aumentado levemente, persiste la cavitación paramediastínica del lóbulo superior derecho. Tubo de drenaje pleural dirigido hacia el vértice a derecha, neumotórax laminar derecho. Leve derrame pleural bilateral, mayor a derecha. Material lineal de sutura metálica en relación al lóbulo superior e inferior derechos. Aorta y arteria pulmonar de calibre normales. Corazón de tamaño normal. Vía venosa yugular derecha con extremo distal en vena cava superior. Sonda enteral por esófago torácico con extremo dirigido al estómago. Numerosos linfonodos mediastínicos paratraqueales y subcarinales de hasta 10 mm no confluentes.
Impresión: Incremento de consolidación de predominio en lóbulos inferiores bilateral, aparición de nuevas cavitaciones en su espesor. Leve hidroneumotórax derecho.